INFORME DE TC DE TÓRAX

DESCRIPCIÓN DE HALLAZGOS:
Árbol tráqueo bronquial principal permeable. Parénquima pulmonar de estructura conservada, sin focos de condensación ni nódulos pulmonares mayores a 3 mm. No se observa derrame pleural. Grandes vasos mediastínicos de calibre normal. Corazón de tamaño normal. Pericardio sin alteraciones. No se observan linfonodos mediastínicos mayores a 10 mm. Esqueleto torácico sin alteraciones. Leve asimetría de tórax, mayor a derecha, lo que carece de significado patológico. No se observan procesos expansivos ni colecciones.

IMPRESIÓN DIAGNÓSTICA:
Examen sin hallazgos significativos.